TC DE TÓRAX

HALLAZGOS:
Tráquea y bronquios principales permeables. No se observa condensaciones pulmonares. Nódulo espiculado con broncograma aéreo de 11 mm en el segmento superior del LII (imagen 118 serie 1), no presenta cambios significativos respecto a estudio anterior. Han aumentado de tamaño dos nódulos sólidos de 4 mm en el segmento apical del lóbulo superior derecho y basal lateral del lóbulo inferior derecho (imágenes 43 y 116 serie 1), que previamente medían 2 mm. Han aparecido nódulos sólidos de hasta 5 mm en el segmento basal posterior del lóbulo inferior izquierdo (imágenes 180, 177 y 195 serie 1). Persisten nódulos de hasta 3 mm (imágenes 88, 152, 176, serie 1) sin cambios respecto a examen previo. Pleura y pericardio sin alteraciones. Corazón de tamaño normal. Grandes vasos mediastínicos de trayecto y calibre normales. Persisten los linfonodos mediastínicos, el mayor paratraqueal inferior izquierdo mide 11mm, sin cambios. Esqueleto torácico sin lesiones óseas destructivas. Reservorio de quimioterapia en región pectoral derecha con catéter venoso cuyo extremo distal se ubica aurícula derecha.

IMPRESIÓN:
Aparición de al menos 3 nuevos nódulos pulmonares sólidos bilaterales y aumento de tamaño de algunos nódulos pulmonares derechos.